Tomografía computada de tórax

Hallazgos:
Examen técnicamente insuficiente, por menor opacificación de la arteria pulmonar y sus ramas. En éstas condiciones no se identifican defectos de llene categóricos que sean compatibles con trombos agudos. El tronco de la arteria pulmonar mide 26 mm de diámetro. Cardiomegalia global. No se observa derrame pericárdico. Restantes grandes vasos mediastínicos de trayecto y calibre habituales. No se observan linfonodos mediastínicos aumentados de tamaño. Árbol traqueobronquial principal permeable. Pulmones parcialmente insuflados. Opacidades en vidrio esmerilado bilaterales de predominio peribroncovasculares y en lóbulos inferiores. Atelectasia parcial del lóbulo medio, posiblemente por ascenso diafragmático derecho. Leve engrosamiento septal liso bibasal y engrosamiento del intersticio peribronquial. Bandas atelectásicas subsegmentarias en la língula y en el segmento basal posterior del lóbulo inferior izquierdo. No se observa derrame pleural. Estructura ósea sin lesiones de aspecto agresivo. En las porciones visibles del abdomen se identifica hepatomegalia, que determina ascenso del diafragma derecho y el bazo es parcialmente visible, alcanzando hasta 130 mm en sus ejes cefalocaudal.

Impresión:
Examen limitado, en éstas condiciones no se evidencia tromboembolismo pulmonar. Cardiomegalia global. Signos de edema pulmonar. Atelectasia parcial del lóbulo medio, posiblemente por ascenso del hemidiafragma derecho. Hepatoesplenomegalia.